TC de tórax

Hallazgos:
Masa sólida que ocupa gran parte del hemitórax derecho, desplazando y comprimiendo el parénquima pulmonar adyacente así como las estructuras mediastínicas, La tráquea se observa disminuida de calibre, permeable. La masa mide aproximadamente 15 x 13,6 x 13 cm, con márgenes bien definidos, de realce levemente heterogéneo tras la administración de medio de contraste,. En relación a esta masa se observa Imágenes líticas en 2° arco costal anterior derecho de borde esclerótico. Recibe irrigación sistémica de ramas intercostales y de la mamaria interna Bronquios fuentes permeables. No se identifica claramente el bronquio para el segmento apical del lóbulo derecho. Atelectasia pasiva del parénquima pulmonar derecho adyacente del lóbulo superior y lóbulo medio. El lóbulo inferior derecho y el pulmón izquierdo se encuentran adecuadamente insuflados, sin focos de condensación. Nódulos pulmonares bilaterales de hasta 4 mm. No se observa derrame pleural ni neumotórax. Aorta permeable y de calibre normal con placas de ateroma parietales calcificadas. Tronco de la arteria pulmonar de calibre normal. Vena cava superior permeable, con lumen filiforme por compresión extrínseca. Corazón de tamaño normal. No se observa derrame pericárdico. Linfonodos cervicales inferiores, mediastínicos prevasculares, subaórticos, paratraqueales superiores e inferiores izquierdos y subcarinales de hasta 15 mm, algunos de ellos calcificados. Hernia hiatal por deslizamiento. Imagen focal esplénica que presenta realce centrípeto tras la administración del medio de contraste. Imágenes quísticas renales bilaterales de hasta 8 mm. Hernia de la pared abdominal paramediana derecha supraumbilical que contiene parte del colon transverso. Nódulos tiroideos bilaterales de hasta 12 mm.

Impresión diagnóstica:
Gran masa sólida derecha aparentemente extrapulmonar asociada a atelectasia pasiva del pulmón adyacente y desplazamiento de estructuras mediastínicas adyacentes. Adenopatías mediastínicas. Lesión focal esplénica que puede corresponder a un hemangioma. Quistes renales bilaterales. Hernia de pared abdominal paramediana supraumbilical derecha que contiene colon transverso. Ateromatosis cálcica aórtica. Nódulos tiroideos.